Descripción de hallazgos:
Vía aérea central principal permeable. No se observan focos contusos ni neumotórax. Opacidades de aspecto atelectásico en el aspecto posterior de ambos lóbulos inferiores. Cisura menor incompleta como variante anatómica y tenue aumento de la densidad parenquimatosa en segmento posterior del lóbulo superior derecho, que impresiona por hipoinsuflación. Nódulo pulmonar derecho con patrón de calcificación benigna de 6 mm. Corazón de tamaño normal. Pericardio fino, sin derrame. Calcificaciones coronarias y en el plano valvular aórtico. Grandes vasos mediastínicos de calibre conservado. Placas parietales calcificadas en aorta y troncos supraaórticos. Tronco de la arteria pulmonar de calibre normal, mide 27 mm. Linfonodos mediastínicos menores de 10 mm, con algunos paratraqueales inferiores, subcarinales e hiliares bilaterales calcificados. Fractura de aspecto agudo y no desplazada del 4º arco costal anterior derecho. Pequeña hernia hiatal por deslizamiento. Cálculos calcificados intravesiculares.

Impresión diagnóstica:
Fractura reciente y no desplazada del 4º arco costal anterior derecho. Ateromatosis aórtica, coronaria y de vasos supraaórticos. Pequeña hernia hiatal. Colelitiasis.